Descripción de hallazgos:
Árbol tráqueo-bronquial principal permeable. Grandes vasos mediastínicos de trayecto y calibre normal. Pulmones bien insuflados, sin imágenes de condensación Nódulo de 6 mm en segmento anterior del LSI (img 123). Bandas atelectásicas bibasales. No se observa derrame pleural. No se observa linfonodos mediastínicos con centro adiposo, de tamaño normal. A nivel paratraqueal izquierdo y subcarinal. Corazón de tamaño normal. Osteocondrosis dorsal.

Impresión diagnóstica:
Nódulo pulmonar indeterminado del LSI, se sugiere controlar evolución en 3 o 6 meses.